TOMOGRAFÍA COMPUTADA DE TÓRAX

DESCRIPCIÓN DE HALLAZGOS:
Acentuado artefacto por movimiento respiratorio, que disminuye la calidad de imagen, especialmente en las bases. Vía aérea principal permeable, con secreciones en el lumen de la tráquea. Focos de relleno alveolar y en "empedrado" en ambos pulmones, de predominio central peribroncovascular y en regiones medias y superiores, con algunos focos periféricos con distribución perilobulillar. No se observa derrame pleural. Corazón de tamaño normal. No se identifica derrame pericárdico. Grandes vasos mediastínicos de calibre conservado, con algunas calcificaciones parietales en la aorta. Pequeña hernia hiatal por deslizamiento. No se observaron linfonodos mayores de 10 mm. Hipercifosis dorsal. Sin lesiones óseas de carácter agresivo. Fracturas con signos de consolidación en evolución no desplazadas en octavo y noveno arcos costales anteriores derechos.

IMPRESIÓN:
Neumonía multifocal, con patrón inespecífico para Covid 19, por lo que se debe considerar ésta y otras etiologías en el diagnóstico diferencial. Hernia hiatal. Ateromatosis aórtica. Fracturas costales derechas.